TC de tórax

Descripción de hallazgos:
Control por imágenes de vidrio esmerilado en tomografía previa, sospecha de síndrome riñón pulmón, enfermedad renal crónica etapa V en hemodiálisis. Se compara con tomografía del 31 de mayo de 2019. Hallazgos. Vía aérea principal permeable. Se han resuelto casi completamente las opacidades pulmonares difusas descritas en examen previo, persistiendo sólo tenue vidrio esmerilado perihiliar, mayor a izquierda. No se observa focos de condensación ni nódulos pulmonares sospechosos. Banda parenquimatosa atelectásica basal izquierda. Líquido pleural laminar izquierdo. Grandes vasos mediastínicos permeables y de calibre normal. Leve dilatación de arterias bronquiales. Catéter yugular derecho con extremo en vena cava superior. Corazón con leve dilatación del VI y aumento de grosor de sus paredes. Leve derrame pericárdico. No se observaron adenopatías. Sin lesiones óseas de carácter agresivo.